Informe de TC de tórax
Hallazgos: Árbol traqueo-bronquial principal permeable. Pulmones hipoinsuflados, sin imágenes de condensación ni nódulos pulmonares sospechosos. Enfisema pulmonar centrolobulilllar. Superficies pleurales y pericardio sin alteraciones. Corazón aumentado de tamaño a expensas de cavidades izquierdas, asociado a aumento del calibre de las venas pulmonares. El tronco de la arteria pulmonar de calibre en rango límite superior, mide 36 cm. Como variante anatómica se observa origen de arteria carótida común izquierda a partir de tronco braquiocefálico. Ateromatosis cálcica de la aorta torácica. No se observan linfonodos mediastínicos aumentados de tamaño. Sin evidencias de lesiones óseas de características agresivas. Acuñamiento del cuerpo vertebral de T12.
Impresión diagnóstica: Examen sin evidencias de diseminación secundaria en el tórax. Enfisema pulmonar. Aumento de tamaño cardiaco a expensas de cavidades izquierdas. Aumento de calibre de la arteria pulmonar.